TOMOGRAFÍA COMPUTADA DE TÓRAX
HALLAZGOS: Árbol traqueo-bronquial principal permeable. No se observa imágenes de condensación. Nódulo en vidrio esmerilado de 4 mm, que contacta la cisura mayor derecha, en el segmento posterior del lóbulo superior (imagen 45, serie 6). no se observa otros nódulos pulmonares. Mínimo enfisema pulmonar centrolobulillar y paraseptal. Superficies pleurales y pericardio sin alteraciones. Corazón de tamaño normal, sin derrame pericárdico. Grandes vasos mediastínicos de trayecto y calibre normales. Linfonos axilares derechos aumentados de tamaño hasta 15 mm de diámetro mayor. No se observa linfonodos mediastínicos aumentados de tamaño. No se observa lesiones óseas traumáticas ni destructivas evidentes.
IMPRESIÓN: Adenopatías axilares derechas. Pequeño nódulo pulmonar del lóbulo superior derecho, inespecífico.